INFORME DE TC DE TÓRAX

HALLAZGOS:
Árbol traqueo-bronquial principal permeable. Leve engrosamiento difuso de las paredes bronquiales. En el segmento superior del lóbulo inferior derecho se observan dos nódulos subleurales de 9 y 4 mm diámetro (cortes 168 y 177 respectivamente). Nódulo calcificado en segmento basal posterior de lóbulo inferior izquierdo, de 7 mm de diámetro (corte 215), benigno. No se observan imágenes de condensación. Leve enfisema pulmonar paraseptal. Opacidades en vidrio esmerilado periféricas bilaterales de predominio basal, que persisten en adquisición en prono se acompañan de aisladas bronquiolectasias por tracción, sin panalización. Superficie pleural y pericardio sin alteraciones. Corazón de tamaño normal. Ateromatosis aortocoronaria. Gran hernia hiatal de contenido gástrico y tejido adiposo. Linfonodos hiliares y mediastínicos normales. Fractura de los arcos anteriores de la cuarta a la décima costillas derechas anteriores, sin desplazamiento significativo, con presencia de puentes óseos. Espondilosis de columna dorsal, con leve disminución de altura anterior de cuerpos vertebrales dorsales inferiores y fusión de éstos. Disminución difusa de la densidad hepática.

IMPRESIÓN DIAGNÓSTICA:
Nódulos pulmonares basales derechos, de naturaleza indeterminada. Signos de enfermedad pulmonar intersticial leve. Enfisema pulmonar leve. Hernia hiatal. Fracturas costales derechas, con signos de consolidación en evolución. Ateromatosis cálcica aortocoronaria. Esteatosis hepática difusa.